Tomografía computada de tórax
Hallazgos: Árbol tráqueo-bronquial principal permeable. Oclusión del bronquio lobar inferior derecho, con broncograma mucoso a distal. Grandes vasos mediastínicos de trayecto y calibre normales. Atelectasia lobar inferior y media derechas. Dos nodulos en lingula y uno en LII, de 4mm cada uno. Opacidades agrupadas en árbol en brote lingular superior. Derrame pleural masivo a derecha, asociado a múltiples masas pleurales de hasta 30mm., bien delimitadas y que realzan con medio de contraste. Linfonodos prevasculares aumentados en número y adenopatias subcarinales de hasta 12mm.. Corazón de tamaño normal.
Impresión: Implantes secundarios pleurales derechos asociado a derrame pleural masivo. Nódulos pulmonares. Atelectasias lobares media e inferior derechas. Adenopatías mediastínicas.